Informe de TC de tórax

Descripción de hallazgos:
Tráquea y bronquios principales permeables. No se observa imágenes de consolidación. Nódulo sólido pulmonar de 5 mm en segmento apical del lóbulo inferior izquierdo (imagen 75), no visible en estudio previo. Pequeñas bullas subpleurales apicales bilaterales, sin cambios. Superficies pleurales y pericardio sin alteraciones. Corazón de tamaño normal. Grandes vasos mediastínicos de trayecto y calibre habituales. No se observan linfonodos mediastínicos aumentados de tamaño. Reservorio de quimioterapia subcutáneo en la pared torácica superior derecha, extremo distal del catéter en vena cava superior. Esqueleto torácico sin lesiones traumáticas ni infiltrativas evidentes.

Impresión diagnóstica:
Nódulo pulmonar izquierdo, de naturaleza indeterminada, no visible en estudio previo. Resto del estudio sin cambios.